Antecedentes clínicos:
Neoplasia recto operado. Nódulo en el lóbulo superior derecho. Pequeños nódulos inferiores sugerentes de compromiso inflamatorio de la vía aérea. Se compara con tomografía de junio de 2018.

Descripción de hallazgos:
La lesión nodular apical derecha no presenta cambios de morfología ni tamaño. Tampoco se observan cambios en las imágenes lineales, vidrio esmerilado y engrosamientos subpleural adyacente. Se han resuelto los pequeños nódulos inferiores descritos previamente. No han aparecido nódulos sospechosos. No se observa derrame pleural. Corazón y grandes vasos sin cambios. No se identifican adenopatías hiliares o mediastínicas. Estructura ósea sin lesiones destructivas o infiltrativas. Litiasis renal izquierda

Impresión:
Lesión nodular apical derecha estable. Regresión de los pequeños nódulos pulmonares de aspecto inflamatorio visualizados previamente. Resto del estudio sin variaciones.